TC de tórax

Hallazgos:
Árbol traqueo-bronquial principal permeable. Derrame pleural izquierdo leve a moderado, sin signos de loculación y con densidad en rango líquido. Atelectasia en los segmentos basales del lóbulo inferior izquierdo en relación al derrame. Derrame pleural pleural marginal derecho y escasas opacidades atelectásicas adyacentes. No se observan focos de condensación o nódulos mayores de 3 mm. Corazón de tamaño normal. Pericardio sin alteraciones. Grandes vasos mediastínicos de trayecto y calibre normales. No se observan linfonodos mediastínicos aumentados de tamaño. Pequeñas várices periesofágicas, sin cambios. Esqueleto torácico con cambios degenerativos y disminución de altura de los cuerpos de T9 y T11, sin cambios.

Impresión:
Derrame pleural izquierdo leve a moderado con atelectasia pulmonar adyacente. Derrame pleural marginal derecho.